TC de tórax
Hallazgos: Vía aérea principal permeable. No se observa focos de condensación ni nódulos pulmonares sospechosos. No hay elementos de enfermedad pulmonar intersticial. No se observa derrame pleural. Superficie pleural lisa. Grandes vasos mediastínicos de calibre normal. No se identifica adenopatías mediastínicas. Linfonodos axilares bilaterales aumentados de tamaño hasta 21 mm. Esqueleto torácico sin lesiones infiltrativas.
Impresión diagnóstica: Adenopatías axilares bilaterales.